TOMOGRAFÍA COMPUTADA DE TÓRAX

DESCRIPCIÓN DE HALLAZGOS:
Vía aérea central permeable. Se identifica enfermedad pulmonar multifocal con áreas de atenuación en vidrio esmerilado y áreas condensantes de distribución al azar, comprometiendo todos los lóbulos pulmonares. Se identifican múltiples tenues opacidades centro-lobulillares, mal definidas, de contornos irregulares, algunas con morfología de árbol en brote. En el lóbulo inferior derecho se asocia patrón de condensación perilobulillar. No se observan nódulos pulmonares en estas condiciones. No hay signos de derrame pleural ni neumotórax. Grandes vasos mediastínicos de calibre y trayecto normales. Corazón de tamaño normal. No se observa derrame pericárdico. Linfonodos mediastínicos de aspecto reactivo a nivel subaórtico-paratraqueales, subcarinales e hiliares de predominio derecho, menores de 10 mm.

IMPRESIÓN:
Enfermedad pulmonar multifocal. La presencia de densidades centrolobulillares con morfología de árbol en brote inclina hacia etiología de naturaleza infecciosa. El diagnóstico diferencial incluye neumonia organizada y vasculitis.